Hallazgos:
Examen técnicamente adecuado, con buena opacificación de la arteria pulmonar y sus ramas. No se observan defectos de llene en el árbol arterial pulmonar compatibles con trombos. Tronco de la arteria pulmonar de 30,5 mm de diámetro. Cámaras cardiacas de tamaño conservado, con relación VD/VI < 1. Sin derrame pericárdico. Grandes vasos mediastínicos sin alteraciones. Árbol traqueo-bronquial principal permeable. Pulmones adecuadamente insuflados. Se identifican múltiples opacidades centrolobulillares bilaterales con morfología en árbol en brote, de predominio en el lóbulo inferior izquierdo. Se asocia a un foco de condensación del segmento superior del lóbulo inferior izquierdo. Múltiples adenopatías mediastínicas, perihiliares y supraclaviculares, algunas de ellas de centro hipodenso, de hasta 26 mm. No se identifica derrame pleural ni neumotórax. Esqueleto torácico sin lesiones. Incidentalmente se identifica bazo aumentado de tamaño.

Impresión:
Examen sin evidencias de tromboembolismo pulmonar. Opacidades centrolobulillares bilaterales y focos condensación del lóbulo inferior izquierdo compatibles con proceso inflamatorio-infeccioso asociado a adenopatías de centro hipodenso. Considerar dentro de las etiologías probables TBC. Tronco arteria pulmonar de tamaño aumentado. Esplenomegalia, se sugiere estudio dirigido.